TOMOGRAFÍA COMPUTADA DE TÓRAX
DESCRIPCIÓN DE HALLAZGOS: Árbol traqueo-bronquial principal permeable. Resolución de los focos de relleno alveolar. Persiste la atelectasia parcial del lóbulo inferior derecho y atelectasias subsegmentarias en el lóbulo inferior izquierdo. No se observan nódulos pulmonares sospechosos. Persiste el derrame pleural laminar derecho, de similar cuantía. Corazón de tamaño normal. Pericardio sin alteraciones. Grandes vasos mediastínicos de calibre conservado. No se observan adenopatías mediastínicas, hiliares ni axilares. Fractura por aplastamiento de T7, fracturas costales bilaterales y lipoma subescapular derecho sin cambios. Catéter venoso central derecho de inserción periférica, con extremo distal en aurícula derecha. Sonda por esófago, avanzada a abdomen.